Tomografía computada de tórax
Hallazgos: Examen realizado con administración de contraste oral. Persiste zona de perforación en esófago distal, en su aspecto lateral izquierdo, con salida del medio de contraste y gas al mediastino, conformando una colección hidroaérea periesofágica, que actualmente mide 56 mm, de menor tamaño respecto al examen previo, con comunicación hacia la cavidad pleural derecha. Reabsorción del neumomediastino y enfisema de partes blandas en el cuello. Dos tubos de drenaje periesofágicos en relación a la colección, y otro tubo de drenaje perigástrico. Sonda enteral con extremo distal intragástrico. Catéter venoso yugular derecho con extremo distal en VCS. Árbol traqueo-bronquial principal permeable, con pequeño traqueocele posterolateral derecho. Pulmones hipoinsuflados, de difícil caracterización por artefacto de movimiento. En estas condiciones, se identifican atelectasias pasivas de ambos lóbulos inferiores, de predominio a derecha. Las alteraciones descritas en ambos lóbulos superiores, no presentan cambios. Moderado derrame pleural loculado a derecha, con realce de las hojas pleurales. Leve derrame pleural libre a izquierda. Corazón y grandes vasos mediastínicos, sin cambios. Linfonodos mediastínicos y perihiliares derechos, levemente aumentados de tamaño, de aspecto reactivo.
Impresión: Perforación del esófago torácico distal conocida, con colección hidroaérea periesofágica de menor tamaño, comunicada a cavidad pleural derecha. Derrame pleural bilateral, de mayor cuantía y loculado a derecha. Resto sin cambios significativos.